TC de tórax
Descripción de hallazgos: Árbol tráqueo-bronquial principal permeable. Grandes vasos mediastínicos de calibre normal. Variante anatómica (arteria subclavia derecha aberrante). Pulmones bien insuflados, sin imágenes de condensación. Nódulo solido de 4 mm en el segmento anterior del lóbulo superior izquierdo. No se observa derrame pleural. No se observa linfonodos mediastínicos aumentados de tamaño. Corazón de tamaño normal.
Impresión: Pequeño nódulo pulmonar de naturaleza indeterminada. Arteria subclavia derecha aberrante.